TC de tórax

Hallazgos:
Cambios postquirúrgicos en región cervical anterior, con corchetes en plano cutáneo, enfisema de partes blandas, leve cantidad de líquido y leve neumomediastino. No se observan colecciones delimitadas. Sonda de drenaje con extremo distal supraesternal. Material de sutura en relación al lóbulo tiroideo derecho, observándose hacia posterior una imagen nodular sólida alargada de 29 mm x 8 mm. Árbol tráqueo-bronquial principal permeable, con secreciones en la carina y bronquio fuente derecho. Arquitectura pulmonar conservada. No se observa imágenes de condensación ni nódulos sospechosos. Opacidades micronodulares centrolobulillares con atenuación de vidrio esmerilado de distribución difusa en ambos campos pulmonares. Opacidades de aspecto hipoventilatorio bibasales. Atelectasias subsegmentarias basales izquierdas. Superficie pleural y pericardio sin alteraciones. Origen común del tronco braquiocefálico y arteria carótida común izquierda (arco bovino). Placas calcificadas en aorta torácica y vasos supraaórticos. Disminución de calibre de vena yugular interna derecha. Corazón de tamaño normal. Calcificaciones coronarias y mitroaórticas. No se observa linfonodos mediastínicos mayores de 10 mm ni derrame pleural. Fractura consolidada en undécimo arco costal posterior derecho. Signos de reabsorción ósea en cabezas humerales y apófisis coracoides derecha. Severa atrofia renal bilateral.

Impresión:
Cambios postquirúrgicos cervicales y leve neumomediastino. Hallazgos sugerentes de adenoma paratiroideo derecho. Micronódulos pulmonares bilaterales en vidrio esmerilado, que pudieran ser de origen inflamatorio o estar en contexto de enfermedad renal de base. Ateromatosis cálcica aorto-coronaria.